TC de tórax
Hallazgos: Severa disminución de calibre traqueal en su porción intratorácica superior alcanzando un diámetro mínimo de 1 mm al nivel de T2-T3, con una extensión aproximada de 27 mm. La glándula tiroides se encuentra marcadamente aumentada de tamaño, extendiéndose al mediastino superior, mide 80 mm en su eje transverso, 51 mm de diámetro anteroposterior a derecha y 64 mm a izquierda y condiciona la disminución de calibre de la tráquea previamente descrita y desplazamiento de los vasos supraaórticos. Los vasos tiroideos son prominentes, especialmente izquierda, miden hasta 3 mm. Parénquima pulmonar sin imágenes de condensación. Nódulo sólido en segmento lingular del lóbulo superior izquierdo, que mide 8 mm. Linfonodos peritiroideos de hasta 14 mm de diámetro mayor. Corazón de tamaño normal. Pericardio sin alteraciones. Grandes vasos mediastínicos de trayecto y calibre normales. No se observa derrame pleural. Esqueleto torácico sin evidencia de lesión destructiva. Pequeñas hernias diafragmáticas posteriores con contenido adiposo.
Impresión: Bocio endotorácico asociado a estenosis crítica de la tráquea. Nódulo pulmonar izquierdo, de aspecto indeterminado.